Tomografía computada de tórax
Hallazgos: Árbol traqueo - bronquial principal permeable. No se observan imágenes de condensación ni nódulos. Atelectasias subsegmentarias en segmentos basales posteriores bilaterales. Discreta opacidad en vidrio esmerilado, mal definida, en segmento apical del LSD, de aproximadamente 8 mm, de carácter inespecífico. (Imagen 143). Superficie pleural y pericardio sin alteraciones. Corazón de tamaño normal. Grandes vasos mediastínicos de calibre y trayecto sin alteraciones. No se observan linfonodos mediastínicos aumentados de tamaño. Linfonodos cervicales bajos levemente aumentados de tamaño.
Impresión: Atelectasias subsegmentarias lóbulos inferiores.